Hallazgos: Examen técnicamente adecuado, con buena opacificación de la arteria pulmonar y sus ramas. No se observa defectos de llene en el árbol arterial pulmonar compatibles con trombos. El tronco de la arteria pulmonar mide 21 mm de diámetro. Cámaras cardiacas de tamaño conservado, con relación VD/VI < 1. No se observa derrame pericárdico. Aorta torácica de calibre normal, sin alteraciones parietales. No se observa linfonodos mediastínicos aumentados de tamaño. Discretos engrosamientos pleurales asociados a calcificaciones en la pleura parietal antero superior, basal posterior y diafragmática de forma bilateral. Árbol traqueo-bronquial principal permeable. No se observan imágenes de condensación, opacidades en vidrio esmerilado ni nódulos sospechosos. Esqueleto torácico sin lesiones de aspecto agresivo.
Impresión: Examen sin evidencia de tromboembolismo pulmonar. Calcificaciones pleurales que pueden estar en contexto de enfermedad pleural por asbesto. Esteatosis hepática.